TC de tórax
Hallazgos: Se logra buena opacificación de la arteria pulmonar y sus ramas. Contenido hipodenso que dilata ramas de la arteria pulmonar para segmentos basales del LID, segmento apicoposterior del LSI y segmento basal anteromedial del LII, compatibles con trombos de aspecto agudo. Tronco de la arteria pulmonar de 25 mm de diámetro, normal. Cámaras cardiacas de tamaño en límite normal alto, con relación VD/VI < 1. Reflujo del medio de contraste hasta porción media de venas hepáticas. Aorta de calibre normal. Adenopatías prevasculares, subaórticas, paratraqueales superiores e inferiores de hasta 11 mm. Linfonodos hiliares de hasta 9 mm. Adenopatías cervicales inferiores izquierdas de hasta 11 mm. Derrame pleural bilateral, moderado a derecha y leve a izquierda, con atelectasia pasiva del LID. Árbol traqueo-bronquial principal permeable. Enfisema centrolobulillar y paraseptal bilateral. Imágenes de retículo intralobulillar en lóbulos superiores. No se observa panalización ni gradiente apicobasal. Atelectasias subsegmentarias en LM y língula. Focos de condensación en LM y LII. No se observa nódulos sospechosos. Secuelas de fractura antigua en el 8° y 9° arcos costales posteriores derechos.
Impresión diagnóstica: Tromboembolismo pulmonar agudo en ramas segmentarias del LID, LII y LSI, sin signos categóricos de sobrecarga ventricular. Enfisema pulmonar. Algunos signos de enfermedad pulmonar fibrosante. Se sugiere controlar una vez solucionado el cuadro actual, para su mejor caracterización. Focos de condensación en LM y LII. Derrame pleural bilateral, moderado a derecha y leve a izquierda, con atelectasia pasiva del LID. Adenopatías mediastínicas y cervicales inferiores, inespecíficas.